Hallazgos:
Enfisema centroacinar y paraseptal en ambos pulmones más evidente en el lóbulo superior. En el lóbulo superior derecho se identifica cuatro pequeños nódulos, el mayor de ellos de aproximadamente 7 mm de diámetro. Nódulo de 3 mm en el lóbulo medio. Nódulo de 4,5 mm en el segmento ápico-posterior del lóbulo superior izquierdo. Nódulo de 3 mm en el segmento ápico-posterior del lóbulo superior izquierdo. Se identifican pequeñas calcificaciones en el espesor de todos ellos. Pequeñas placas de engrosamiento pleural en ambos hemitórax, algunas de ellas calcificadas. Las estructuras vasculares y mediastínicas sin alteraciones. No se observan linfonodos mediastínicos aumentados de tamaño. En la región subcarinal se observa linfonodos calcificados. Cámaras cardiacas de tamaño normal. Calcificaciones en los velos de la válvula aórtica.

Impresión:
Pequeños nódulos pulmonares parcialmente calcificados, de aspecto residual. Enfisema pulmonar. Ateromatosis cálcica aórtica. Calcificaciones de la válvula aórtica.